Informe de TC de tórax

Hallazgos:
Árbol tráqueo-bronquial principal permeable. Pulmones bien insuflados, sin imágenes de condensación. Bronquiectasias e impactación mucosa descrito en estudios previos sin variaciones significativas. Pequeños nódulos y opacidades nodulares sin variaciones. Grandes vasos mediastínicos de trayecto y calibre normal. No se observa derrame pleural. No se observa linfonodos mediastínicos aumentados de tamaño. Corazón de tamaño normal.

Impresión:
Pequeños nódulos pulmonares, de naturaleza indeterminada, sin cambios. Bronquiectasias.